Informe de TC de tórax

Descripción de hallazgos:
Vía aérea principal permeable. No se observa focos de condensación. Tampoco nódulos pulmonares. Sin derrame pleural. Grandes vasos mediastínicos permeables y de calibre conservado. Corazón de tamaño normal, no se observa derrame pericárdico. Leve aumento de tamaño de la glándula tiroides. No se identificaron adenopatías. Sin lesiones óseas de carácter destructivo.

Impresión:
Sin evidencia de diseminación torácica. Bocio.